TC DE TÓRAX

HALLAZGOS:
Árbol traqueo-bronquial principal permeable. Pulmones sin imágenes de condensación. Granuloma calcificado en lóbulo superior derecho. Nódulo sólido de 4 mm en el segmento apicoposterior de lóbulo superior izquierdo (imágenes 45). Superficies pleurales y pericardio sin alteraciones. Corazón de tamaño normal. Grandes vasos mediastínicos de trayecto y calibre normales. No se observa linfonodos mediastínicos aumentados de tamaño. Esqueleto torácico sin lesiones destructivas ni infiltrativas evidentes. Tres quirúrgicos en lecho vesicular. Bazo de tamaño normal, identificando en su espesor una imagen quística subcapsular de contornos regulares de aproximadamente 46 x 37 mm. No se identifican calcificaciones intralesionales ni alteraciones circundantes.

IMPRESIÓN:
Pequeño nódulo pulmonar izquierdo, indeterminado. Lesión quística esplénica, puede corresponder a un pseudoquiste o a una lesión de origen linfático.